TC DE TÓRAX
HALLAZGOS: Vía aérea principal permeable. Algunas secreciones en el lumen del bronquio fuente y bronquios segmentarios izquierdos. Foco de condensación y atelectasia que compromete el lóbulo medio, principalmente el segmento lateral. Condensación y atelectasia de gran parte del lóbulo inferior derecho. Pequeño foco de relleno alveolar periférico en el segmento basal posterior del lóbulo inferior izquierdo. Opacidades en vidrio esmerilado periféricas en lóbulos superiores y peribroncovasculares a derecha. No se observa nódulos sospechosos. Derrame pleural derecho leve a moderado, con densidad cercana al agua. Grandes vasos mediastínicos de calibre normal. Como variante, la vena innominada tiene un curso retroaórtico. Corazón de tamaño normal. Calcificaciones en arterias coronarias, aorta y troncos supraaórticos. Linfonodos mediastínicos de hasta 15 mm a nivel subcarinal y algunos linfonodos hiliares derechos. Esqueleto torácico sin lesiones destructivas.
IMPRESIÓN: Focos de condensación y atelectasia pulmonares derechos según lo descrito. Pequeños foco de relleno alveolar basal izquierdo y opacidades en vidrio esmerilado en lóbulos superiores, de aspecto inflamatorio-infeccioso. Moderado derrame pleural derecho. Linfonodos mediastínicos levemente aumentados de tamaño. Ateromatosis cálcica aorto-coronaria y de troncos supraaórticos.